TC de tórax

Descripción de hallazgos:
Examen técnicamente adecuado, con buena opacificación de la arteria pulmonar y sus ramas. No se observan defectos de llene en el árbol arterial pulmonar compatibles con trombos. Tronco de la arteria pulmonar de calibre normal, mide 27 mm de diámetro a nivel de la bifurcación. Cámaras cardiacas de tamaño conservado, sin desviación del septo y con relación VD/VI < 1. Calcificaciones en el plano valvular aórtico y de vasos coronarios. Grandes vasos mediastínicos de calibre y trayecto normales. Ateromatosis cálcica aórtica y de vasos supraaórticos. Superficies pleurales y pericardio sin alteraciones. Árbol traqueo-bronquial principal permeable. No se observan imágenes de condensación ni sospechosos. Nódulo de 4 mm en el segmento basal anteromedial del lóbulo inferior izquierdo (imagen 224), inespecífico. Nódulo calcificado de 5 mm LSI, aspecto benigno. Atelectasias subsegmentarias en el lóbulo medio, língula y ambos lóbulos inferiores. No se identifican linfonodos mediastínicos ni hiliares aumentados de tamaño. Esqueleto torácico sin lesiones de aspecto agresivo. Cambios degenerativos de columna dorsal. Fracturas antiguas de arcos posteriores de la 8ª al 10ª costillas derechas. Lesión hipodensa hepática de 24 mm en el segmento VIII-IVa.

Impresión:
Examen sin evidencias de tromboembolismo pulmonar. Nódulo LII, aspecto indeterminado y nódulo LSI, aspecto benigno. Ateromatosis cálcica aortocoronaria y de vasos supraaórticos. Cambio degenerativo de columna dorsal. Fracturas antiguas costales derechas. Lesión hipodensa hepática.